Tomografía computada de tórax

Hallazgos:
Estenosis leve (aproximadamente un 40%) de la tráquea subglótica sin variación. Tráquea torácica y bronquios principales permeables sin lesiones endoluminales. Signos de una lobectomía superior izquierda (língula), con disminución de volumen de ese campo pulmonar, y desviación hacia la izquierda de estructuras mediastínicas. En torno al bronquio ántero-medial del lóbulo inferior izquierdo hay un nódulo de 3 mm que no ha variado. Persisten los signos de enfermedad intersticial caracterizados por opacidades reticulares de distribución preferente periférica y en la región posterior de ambos lóbulos inferiores, con áreas de cambios enfisematosos. En el segmento superior del lóbulo inferior derecho hay una imagen de forma irregular de base pleural, que mide aproximadamente 15 a 16 mm, que no estaba presente en estudio previo, si bien puede corresponder a un foco inflamatorio no se puede descartar otra etiología por lo que se sugiere controlar. En mediastino no hay adenopatías. El corazón y los vasos tienen calibre normal y son permeables, deformación de la arteria pulmonar izquierda secundaria a lobectomía. No hay derrame pleural ni pericárdico. Moderada ateromatosis del arco aórtico.

Impresión diagnóstica:
Opacidad focal periférica del lóbulo inferior derecho, si bien puede ser de origen inflamatorio se sugiere controlar. Estenosis de la tráquea subglótica, estable. Nódulo pulmonar izquierdo, también estable. Enfermedad pulmonar intersticial sin variación significativa.